TC de tórax

Descripción de hallazgos:
Vía aérea central permeable. Pulmones sin focos de condensación ni nódulos sospechosos. Imágenes aisladas de enfisema paraseptal y centrolobulillar. No se observa derrame pleural ni neumotórax. Corazón de tamaño normal. Grandes vasos mediastínicos de calibre y trayectos normales. Escasas palcas de ateroma calcificadas aórticas. No se observa linfonodos mediastínicos aumentados de tamaño. No se aprecian lesiones óseas destructivas.

Impresión:
Examen sin evidencia de diseminación intratorácica de su patología de base. Leve enfisema pulmonar.